TC de tórax

Hallazgos:
Adecuada opacificacion de la arteria pulmonar y sus ramas. Tronco de la arteria pulmonar de calibre conservado, mide 1.9 cms. No se observan defectos de llenado intraluminales. Relación VD/VI menor a 1. Aorta de trayecto y calibre normal Pulmones bien insuflados, sin sombras de condensación. Nódulo pulmonar en el segmento lateral del lóbulo medio, de 2 mm. Nódulo subpleural de 1.5 mm en el segmento superior del lóbulo inferior derecho. Leve derrame pleural izquierdo. Linfonodos paraaorticos y pretraqueales, todos menores a 10 mm. Corazón de tamaño normal. Hernia hiatal.

Impresión:
Examen negativo para tromboembolismo pulmonar. Leve derrame pleural izquierdo. Hernia hiatal. Pequeños Nódulos pulmonares de aspecto inespecifico.